HALLAZGOS:
Árbol tráqueo-bronquial principal permeable. Condensación y atelectasia del aspecto posterior de los segmentos superior, basal posterior y basal lateral del lóbulo inferior derecho. Atelectasias subsegmentarias del lóbulo inferior izquierdo. Neumotórax derecho de moderada cuantía. Derrame pleural laminar a derecha, sin realce periférico. No se observa linfonodos mediastínicos aumentados de tamaño. Grandes vasos mediastínicos de trayecto y calibre normal. Placas de ateroma, algunas calcificadas, de la pared aórtica, de los vasos supraaórticos y en la mesentérica superior. Dudoso defecto de llene en la aurícula derecha que pude correspoder a un trombo intracavitario. Corazón de tamaño normal, sin derrame pericárdico. Quistes parapiélicos renales bilaterales.

IMPRESIÓN DIAGNÓSTICA:
Neumotórax derecho de moderada cuantía. Condensación y atelectasia basal derecho. Derrame pleural laminar a derecha. Posible trombo intracavitario de la aurícula derecha. Ateromatosis de la aorta, de las arterias supraaórticas y de la arteria mesentérica superior.